TC de tórax

Hallazgos:
Artefacto metálico producido por prótesis humeral izquierda. Árbol traqueo-bronquial principal permeable. Pulmones sin imágenes de condensación. Pequeño nódulo en el segmento basal anteromedial del lóbulo inferior izquierdo, mide 3 mm (imagen 219), sin cambios de tamaño respecto a examen previo. No ha aparecido nuevos nódulos mayores a 4 mm. Superficies pleurales y pericardio sin alteraciones. Corazón de tamaño normal. Grandes vasos mediastínicos de trayecto y calibre conservados. No se observan linfonodo mediastínicos aumentados de tamaño. Esqueleto torácico sin lesiones traumáticas ni infiltrativas evidentes. Pequeño cálculo calcificado de 3 mm en el seno renal izquierdo.

Impresión diagnóstica:
Pequeño nódulo pulmonar izquierdo sin cambios respecto a examen previo. Nefrolitiasis izquierda no obstructiva.